Informe de TC de tórax

Hallazgos:
Se logra adecuada opacificación de la arteria pulmonar y de sus ramas. Tronco de la arteria pulmonar de calibre normal, mide 2.8 cm. de diámetro. No se identifican defectos de llene sugerentes de trombos. Aorta de calibre normal. No se observa dilatación de arterias bronquiales. Arbol tráqueo bronquial principal permeable. No se observan focos de condensación ni nódulos pulmonares. No observo linfonodos mediastínicos aumentados de tamaño.

Impresión diagnóstica:
Examen negativo para tromboembolismo pulmonar.